Informe de TC de tórax

Hallazgos:
Vía aérea principal permeable. No se observa imágenes de condensación. No se observan nódulos pulmonares mayores de 5 mm. Nódulo pulmonar de 2 mm en segmento apical del lóbulo superior derecho (imagen 82), sin cambios significativos con respecto a control previo. No han aparecido nuevos nódulos. Derrame pleural ni con densidad del líquido a derecha en la región paravertebral derecha y subcarinal. Pericardio sin alteraciones. Corazón de tamaño normal. Grandes vasos mediastínicos de trayecto y calibre normales. Linfonodos retrocrurales derechos entre ha aumentado de tamaño hasta 8 mm. Se observa una imagen ovalada de baja densidad del mediastino posterior, de 62 mm en su eje mayor, que impresiona corresponder al conducto torácico dilatado, dados los antecedentes. Corchetes metálicos en región subcarinal. Esqueleto torácico sin lesiones traumáticas ni infiltrativas evidentes.

Impresión:
Pequeñas adenopatías retrocrurales derechas, estables. Dilatación del conducto torácico. Leve derrame pleural derecho. Pequeño nódulo pulmonar derecho, estable.